INFORME DE TC DE TÓRAX
HALLAZGOS: Persisten los nódulos pulmonares visibles en estudios previos. El nódulo de la língula que antes medía 2 cm. actualmente mide 1.6 cm.. Un nodulo del segmento basal posterior del LII que media 11 mm actualmente mide 13,5 mm. Los restantes nodulos no presentan cambios. Se mantiene las opacidades en vidrio esmerilado periférica subpleurales con algunos infiltrados reticulares subpleurales y opacidades lineales periféricas. El árbol tráqueo bronquial principal se encuentra permeable. Los grandes vasos mediastínicos de trayecto y calibre normal. Calcificaciones parietales de la aorta. Corazón de tamaño conservado. Persisten de igual tamaño la adenopatía pre-vascular derecha.
IMPRESIÓN DIAGNÓSTICA: Control de nódulos pulmonares, con estabilidad de la mayoría de ellos, disminución de tamaño del nódulo lingular y aumento del nódulo del segmento basal posterior del LII. No se observa aparición de otros nódulos pulmonares. Adenopatía mediastínica sin variación. Persisten signos de enfermedad intersticial difusa. Ateromatosis cálcica aórtica.